Hallazgos: Tubo endotraqueal con extremo distal a 7 cm de la carina Vía venosa central con su extremo distal insinuándose a la aurícula derecha. Importante disminución de calibre del bronquio segmentario lateral del lobulo medio a nivel de su emergencia. Foco de condensación con broncograma aéreo en el aspecto posterior de ambos lóbulos inferiores, asociado a atenuación en vidrio esmerilado del lóbulo medio que presenta un foco heterogéneo de relleno alveolar. Tras la administración de contraste se identifican las arterias bronquiales, las cuales presentan calibre en el limite normal superior. Arteria bronquial accesoria derecha prominente, originándose en la arteria subclavia derecha. El tronco de la arteria pulmonar presenta adecuado calibre, no identificándose defectos de llene a este nivel ni de sus ramas principales, que sugieran tromboembolismo pulmonar. Corazón de tamaño normal. No se identifican linfonodos mediastínicos aumentados de tamaño. Como hallazgo incidental se observa contenido espontáneamente denso en la pared dependiente de la vesícula, sugerente de colelitiasis.
Impresión: Foco de condensación bibasal posterior. Prominencia de las arterias bronquiales y presencia de la arteria bronquial accesoria derecha, asociado a área de atenuación en vidrio esmerilado del lóbulo medio derecho posiblemente por sangre.